TOMOGRAFÍA COMPUTADA DE TÓRAX
HALLAZGOS: Examen técnicamente adecuado, con buena opacificación de la arteria pulmonar y sus ramas. No se observan defectos de llene en el árbol arterial pulmonar compatibles con trombos. Tronco de la arteria pulmonar de 26 mm de diámetro. Cámaras cardiacas de tamaño conservado, con relación VD/VI < 1. Grandes vasos mediastínicos sin alteraciones. Leve aumento de tamaño de linfonodos mediastínicos, el mayor de 13 mm prevascular. Superficies pleurales y pericardio sin alteraciones. Árbol traqueo-bronquial principal permeable. Pulmones adecuadamente insuflados. Múltiples focos de condensación periféricos, con broncograma aéreo, que comprometen principalmente los segmentos apical y posterior del LSD, ápicoposterior del LSI, superior y basales posteriores del LID, y superior y lateral del LII, asociado a algunas imágenes de árbol en brote.
IMPRESIÓN DIAGNÓSTICA: Examen sin evidencias de tromboembolismo pulmonar. Múltiples focos de condensación bilaterales que plantea como primera posibilidad una neumonia multifocal. El diagnóstico diferencial se plantea con un COP.